DESCRIPCIÓN DE HALLAZGOS: Árbol tráqueo-bronquial principal permeable. Grandes vasos mediastínicos de trayecto y calibre normal. Pulmones bien insuflados, sin imágenes de condensación. Pequeño nódulo calcificado en el segmento anterior del lóbulo superior derecho. No se observa derrame pleural. No se observa linfonodos mediastínicos aumentados de tamaño. Corazón de tamaño normal. Dilatación esofágica en todo su trayecto intratoráxico, en su tercio distal se observan cambios posquirúrgicos.
IMPRESIÓN: Examen sin evidencias de diseminación intratorácica de su enfermedad de base..